Informe de TC de tórax
Hallazgos: Tráquea y bronquios principales permeables, de calibre conservado. Campos pulmonares sin imágenes de condensación. Se observan numerosos quistes de pared fina, de hasta 25 mm de diámetro, distribuidos en ambos campos pulmonares, predominantemente en los lóbulos inferiores. No se identifican nódulos pulmonares sospechosos. No se observa derrame pleural. Corazón de tamaño normal. Mínima cantidad de líquido pericárdico. Calcificaciones ateromatosas en las arterias coronarias. Dilatación del tronco de la arteria pulmonar, mide hasta 32 mm de diámetro. El resto de los grandes vasos mediastínicos son de calibre y trayecto conservado. No se observan linfonodos mediastínicos aumentados de tamaño. Esqueleto óseo torácico sin lesiones destructivas.
Impresión: Enfermedad quística pulmonar de características no específicas, que entre otras causas puede estar relacionada a una enfermedad autoinmune (neumonia intersticial linfocítica). Dilatación del tronco de la arteria pulmonar. Mínima cantidad de líquido pericárdico. Ateromatosis cálcica coronaria.